Hallazgos:
Árbol traqueobronquial principal permeable. No se observan imágenes de condensación. Nódulos calcificados en el segmento posterior del lóbulo superior derecho y en el segmento lateral del lóbulo medio de hasta 4 mm, benignos (imagen 95 y 130). No se identifican otros nódulos sospechosos. Tenue retículo subpleural posterior bilateral, algo más marcado a derecha, con aspecto retículo-nodular en el lóbulo superior derecho. Opacidad de aspecto cicatricial en el segmento medial del lóbulo medio, asociado a bronquiectasias cilíndricas. Algunas atelectasias subsegmentarias en lóbulo inferior izquierdo. Superficies pleurales y pericardio sin alteraciones. Grandes vasos mediastínicos de calibre y trayecto conservados. Corazón de tamaño normal. Dilatación del esófago torácico en su trayecto con contenido líquido y gas. No se observan engrosamientos parietales. No se observan linfonodos mediastínicos ni hiliares aumentadas tamaño. No se observan lesiones óseas traumáticas ni destructivas.

Impresión:
No se observan hallazgos sugerentes de una enfermedad neoplásica en el tórax. Signos de enfermedad intersticial inicial. Dilatación esofágica.